TOMOGRAFÍA COMPUTADA DE TÓRAX

HALLAZGOS:
Vía aérea central permeable. Parénquima pulmonar poco insuflado, opacidades en banda en las bases, y aumento de la densidad en vidrio esmerilado, que pudiesen corresponder a fenómenos hipoventilatorios. No se observa derrame pleural ni pericárdico. Corazón de tamaño global conservado. Grandes vasos del mediastino de calibre normal. Presencia de múltiples linfonodos mediastínicos, que no superan los 10 mm de diámetro. Vía venosa derecha con extremo distal en unión cavo atrial. Dilatación difusa del esófago torácico, y engrosamiento de su trayecto distal sin cambios significativos. No observo lesión ósea destructiva.

IMPRESIÓN:
Opacidades posiblemente hipoventilatorias en ambos campos pulmonares. Signos de un trastorno motor esofágico. Engrosamiento parietal del esófago distal, sin cambios significativos.